TC de tórax

Hallazgos:
Árbol tráqueo-bronquial principal permeable. Grandes vasos mediastínicos de trayecto y calibre normal. Tortuosidad del tronco arterial braquiocefálico derecho. Ateromatosis cálcica de la aorta ascendente, arco aórtico, de la aorta descendente y del tronco braquiocefálico derecho. Bocio intratorácico con lóbulo derecho que desplaza hacia la izquierda la tráquea. Nódulos tiroideos bilaterales. Pulmones bien insuflados, con calcificaciones y lesiones de aspecto secuelar en ambos lóbulos superiores. Enfisema paraseptal leve bilateral. No se observa derrame pleural. No se observa linfonodos mediastínicos aumentados de tamaño. Corazón de tamaño normal. Calcificaciones en el anillo de la válvula mitral. Leve derrame pericárdico.

Impresión:
Ensanchamiento mediastínico dado por bocio intratorácico y tortuosidad de troncos supraaórticos. Lesiones de aspecto secuelar en ambos vértices. Enfisema paraseptal leve. Leve derrame pericárdico. Ateromatosis cálcica aortica y de troncos supraaórticos